TC de tórax
Hallazgos: En el territorio vascular pulmonar no se observan defectos de llene que sugieran tromboembolismo agudo ni crónico. El tronco de la arteria pulmonar principal mide 26 mm. Corazón de tamaño normal. La relación ventrículo derecho - ventrículo izquierdo es menor de 1. Aorta y grandes vasos supraaórticos de confifguración y calibre conservado. Linfonodos mediastínicos normales. Hernia hiatal por deslizamiento. Tráquea y bronquios principales permeables y de calibre normal. No se observan focos de condensación ni nódulos. Opacidades de aspecto hipoventilatorio basal posterior bilateral.
Impresión: Sin evidencias de tromboemboembolismo pulmonar actual. Hernia hiatal por deslizamiento.